Hallazgos: Examen técnicamente adecuado, con buena opacificación de la arteria pulmonar y sus ramas. No se observan defectos de llene en el árbol arterial pulmonar compatibles con trombos. Tronco de la arteria pulmonar de 22 mm de diámetro. Cámaras cardíacas de tamaño conservado, con relación VD/VI < 1. Grandes vasos mediastínicos permeables, de calibre normal. Ateromatosis aórtica. No se observan linfonodos mediastínicos mayores de 10 mm. No se identifica derrame pleural ni pericárdico. Vía aérea principal permeable. Escasas opacidades centrolobulillares en el LSD, sin cambios. No se observan imágenes de condensación ni nódulos sospechosos. Bandas atelectásicas basales izquierdas. Esqueleto torácico sin lesiones infiltrativas. Pequeña hernia hiatal.
Impresión: Examen sin evidencia de tromboembolismo pulmonar. Resto del estudio sin cambios significativos.